TC de tórax

Antecedentes:
Osteosarcoma grado 3 maxilar derecho, no se cuenta con exámenes previos.

Hallazgos:
Vía aérea principal permeable. No se observa focos de condensación ni derrame pleural. Pequeños nódulos pulmonares bilaterales calcificados de hasta 3 mm (imágenes 112, 170, 128, serie 1). Banda atelectásica en el lóbulo inferior derecho. Grandes vasos mediastínicos permeables y calibre normal. Corazón de tamaño normal. No se observa derrame pericárdico. No se identifica adenopatías mediastínicas o hiliares. Linfonodos axilares bilaterales levemente aumentados de tamaño hasta 21 mm. Nódulos tiroideos izquierdos, en el mayor heterogéneo que se insinúa hacia el mediastino superior, de 21 mm. Esqueleto torácico sin lesiones destructivas. Nódulo con densidad tejido adiposo en la glándula suprarrenal izquierda, de 9 mm, compatible con mielolipoma.

Impresión:
Pequeños nódulos pulmonares bilaterales calcificados, de naturaleza indeterminada. Adenopatías axilares. Nódulos tiroideos izquierdos.